DESCRIPCIÓN DE HALLAZGOS: Vía aérea principal permeable. No se observa foco de condensación ni nódulos sospechosos. No se observa derrame pleural. Superficies pleurales lisas Grandes vasos mediastínicos de calibre normal. Corazón de tamaño normal. Linfonodos mediastínicos de tamaño normal.
IMPRESIÓN: Examen sin evidencias de diseminación macroscópica intratorácica.